Tomografía computada de tórax

Hallazgos:
Examen técnicamente limitado, con opacificación límite de la arteria pulmonar y con escasa opacificación de sus ramas, asociado a artefacto de movimiento en sus bases. En estas condiciones, no se identifican defectos de llene categóricos que sugieran trombos. Tronco de la arteria pulmonar de 22 mm de diámetro. Cámaras cardiacas de tamaño conservado, con relación VD/VI < 1. No se observa derrame pericárdico. Grandes vasos mediastínicos de trayecto y calibre habitual. No se observan linfonodos mediastínicos aumentados de tamaño. Superficies pleurales sin alteraciones. Árbol traqueo-bronquial principal permeable. Traqueocele superior posterolateral derecho de 13 mm. Extensas opacidades en vidrio esmerilado, asociadas a engrosamiento septal liso, algunas de ellas con tenue patrón "en empedrado" de distribución predominantemente periférica con compromiso de ambos lóbulos superiores y del lóbulo medio. Focos de condensación y opacidades en banda que comprometen la periferia de ambos lóbulos inferiores, asociado a signos de disminución de volumen y pequeños focos de condensación en el segmento apical y posterior del LSD y língula. El compromiso descrito es de aproximadamente un 60% del parénquima pulmonar Esqueleto torácico sin lesiones de aspecto agresivo. Pequeñas calcificaciones mamarias bilaterales. Esteatosis hepática.

Impresión diagnóstica:
Examen limitado, sin evidencias categóricas de tromboembolismo pulmonar. Hallazgos altamente sugerentes de neumonía por COVID 19. Esteatosis hepática.